TC de tórax

Descripción de hallazgos:
Tráquea y bronquios principales permeables. Enfermedad pulmonar difusa fibrosante caracterizada por retículo intralobulillar, bronquiectasias y bronquiolectasias por tracción y presencia de panal, de predominio periferico y basal. Además se observa coexistencia dichas alteraciones enfisema paraseptal y formación de una bula subpleural en lóbulo inferior izquierdo. También se observa enfisema centrolobulillar, leve. No se observan nódulos pulmonares mayores de 5 mm. Tampoco focos de condensación pulmonar. Pleura y pericardio sin alteraciones. El tronco la arteria pulmonar mide 26 mm. Restantes grandes vasos mediastínicos de trayecto calibre normal. Corazón de tamaño normal. Adenopatía paratraqueal baja derecha de 12 mm en su eje menor y axilar izquierda, de 11 mm en eje menor. Adenopatía cervical inferior izquierda de 11 mm. Ascenso diafragmático izquierdo. No se observan lesiones óseas traumáticas ni de aspecto agresivo.

Impresión:
Enfermedad pulmonar difusa fibrosante compatible con neumonía intersticial usual (UIP). Enfisema pulmonar. Adenopatías mediastínicas, axilares y cervical inferior izquierda, inespecíficas.